HALLAZGOS:
Árbol traqueo-bronquial principal permeable. Opacidades en vidrio esmerilado en la periferia de los segmentos lingular superior e inferior, este último asociado a banda atelectásica. No se observa condensaciones. Nódulos pulmonares de hasta 6 mm en el segmentos basal posterior del lóbulo inferior derecho (imagen 213), basal anteromedial del lóbulo inferior izquierdo (239) y basal lateral del lóbulo inferior izquierdo (imagen 278). Pequeños nódulos subleurales y pericisurales bilaterales sugerentes de linfonodos intrapulmonares. No se identifica derrame pleural. Corazón de tamaño normal. Calcificaciones coronarias y del plano valvular aórtico. Pericardio fino. Grandes vasos mediastínicos de calibre y trayecto normal. Ateromatosis aórtica. No se identifican adenopatías hiliares o mediastínicas mayores a 10 mm. Pequeña hernia hiatal por deslizamiento. Sin lesiones óseas de aspecto agresivo. En porciones visibles del abdomen se observa disminución de la densidad hepática y dos lesiones focales hipodensas en lóbulo izquierdo de hasta 14 mm.

IMPRESIÓN:
Pequeños focos de vidrio esmerilado lingulares de aspecto inflamatorio-infeccioso. Patrón indeterminado para COVID-19. Nódulos pulmonares bilaterales. Controlar en 6-12 meses. Ateromatosis aortocoronaria y degeneración cálcica valvular aórtica. Esteatosis y dos lesiones focales hepáticas no caracterizables. Pequeña hernia hiatal.